Informe de TC de tórax
Hallazgos: Defecto de llene endoluminal, con paso de contraste periférico en rama arterial pulmonar para el lóbulo inferior izquierdo compatible con trombo. Árbol traqueo-bronquial principal permeable. Secreciones en el origen del bronquio fuente derecho. Foco de condensación baja densidad, heterogénea, que compromete los segmentos basales del lóbulo inferior izquierdo y relleno alveolar basal derecho. Escaso derrame pleural bilateral, mayor a izquierda. Pericardio sin alteraciones. Corazón de tamaño normal con relación VD/VI menor a 1. Calcificaciones de arterias coronarias. Restantes vasos mediastínicos de trayecto y calibre normales. Tronco de la arteria pulmonar de calibre conservado, mide 24 mm. Linfonodos mediastínicos e hiliares izquierdos de hasta 11 mm. Esqueleto torácico sin lesiones traumáticas ni infiltrativas evidentes. Sonda enteral con extremo distal en estómago. Nódulos tiroideos bilaterales, con un nódulo mixto dominante a derecha de aproximadamente 38 mm. Catéter yugular derecho con extremo distal insinuado vena cava superior.
Impresión diagnóstica: Tromboembolismo pulmonar del LII, sin signos de sobrecarga ventricular derecha. Focos de condensación bibasales mayor a izquierda. Considerar infarto - hemorragia pulmonar. Escaso derrame pleural bilateral, mayor a izquierda. Ateromatosis aortocoronaria. Bocio nodular.